TC de tórax

Hallazgos:
Árbol traqueo-bronquial principal permeable. Presenta dos pequeños nódulos en pared traqueal que no se movilizan con reflejo de la tos, de aproximadamente 4 mm cada uno. Sin imágenes de condensación. Presenta leve retículo en bases pulmonares en áreas de declive. Bandas atelectásicas subsegmentarias bibasales. Nódulos de 5 mm en segmento medio LM (imagen 97), de 4 mm en segmento basal anterior LID (imagen 124), de 5 mm en segmento basal anteromedial LII (imagen 108 y 128) y 4 mm en segmento basal lateral LII (imagen 132). Superficies pleurales y pericardio sin alteraciones. Corazón de tamaño normal. Aorta de trayecto normal. Aorta ascendente de 38 mm y descendente de hasta 28 mm. Calcificaciones ateromatosas en sus segmentos ascedente, arco aórtico y descendente, junto con calcificaciones en coronarias. Tronco arteria pulmonar de 35 mm Grandes vasos mediastínicos de trayecto y calibre normales. Linfonodos mediastínicos de hasta 10 mm de aspecto reactivo Hernias diafragmáticas posteriores bilaterales, mayor a izquierda. Esqueleto torácico con cambios degenerativos. Sin lesiones traumáticas ni infiltrativas evidentes.

Impresión:
Nódulos pulmonares bilaterales de aspecto indeterminado. Dilatación de aorta descendente. Ateromatosis aórtica y de las coronarias Signos de hipertensión pulmonar.